Descripción de hallazgos:
Vía aérea principal permeable, escasas imágenes de secreciones en el lumen de la tráquea. Focos de condensación en segmentos basales de lóbulos inferiores y lóbulo medio, en este último asociado a disminución de volumen. Opacidades peribroncovasculares centrales en vidrio esmerilado en ambos lóbulos superiores. Derrame pleural laminar bilateral. Grandes vasos mediastínicos de trayecto y calibre conservados, con algunas placas de ateroma calcificadas parietales aórticas. Corazón de tamaño normal. Calcificaciones en arterias coronarias. Linfonodos paraesofágicos derechos de hasta 10 mm.

Impresión:
Foco de condensación en lóbulos inferiores y lóbulo medio. Opacidades en vidrio esmerilado peribroncovasculares bilaterales de aspecto inflamatorio-infeccioso. Derrame pleural laminar bilateral. Ateromatosis cálcica aórtica y de arterias coronarias.